Antecedentes clínicos: Neoplasia de colon etapa 3 operado.
Hallazgos: Tráquea y bronquios permeables. No se observan focos de condensación o nódulos sospechosos. Quiste del espacio aéreo aislado en el lóbulo inferior derecho. Superficies pleurales normales, sin derrame. Aorta torácica y arteria pulmonar de calibre conservado. Placas de ateroma en la pared aórtica. Corazón de tamaño normal. Linfonodos hiliares y mediastínicos de tamaño normal. Osteocondroma de la quinta costilla derecha.
Impresión diagnóstica: Examen sin hallazgos de diseminación en el tórax.